Hallazgos: Árbol tráqueo-bronquial principal permeable. Pulmones adecuadamente insuflados, sin imágenes de condensación ni nódulos sospechosos. Leve enfisema pulmonar. Superficies pleurales y pericardio sin alteraciones. Corazón de tamaño normal. Grandes vasos mediastínicos de trayecto y calibre normales. El tronco de la arteria pulmonar mide 25 mm de diametro. No se observan linfonodos mediastínicos aumentados de tamaño. Linfonodo periesofágico inferior prominente, mide 7 mm. Esqueleto torácico sin lesiones.
Impresión diagnóstica: Examen sin evidencia de diseminación secundaria de primario conocido.